TOMOGRAFÍA COMPUTADA DE TÓRAX

HALLAZGOS:
Tráquea y bronquios principales permeables, de calibre normal. Parénquima pulmonar de estructura normal, sin focos de condensación. Se observa una opacidad nodular de aproximadamente 10 mm, ubicado en el segmento apical posterior. No se observa derrame pleural. Grandes vasos de trayecto normal. La aorta descendente mide 23 mm y la descendente 21 mm. El tronco de la arteria común mide 26 mm. Corazón de tamaño normal. Pericardio sin alteraciones. Linfonodos mediastínicos hiliares y parietales normales.

IMPRESIÓN:
Opacidad nodular en el lóbulo superior izquierdo posiblemente inflamatoria.